TC de tórax

Hallazgos:
Árbol tráqueo-bronquial principal permeable. Han aparecido opacidades en vidrio esmerilado parcheadas de ubicación subpleural y peribroncovascular de predominio basal y posterior, algo mayor a derecha, con algunos focos condensantes periféricos. Leve retículo subpleural posterior, más marcado que en estudio previo. No se observa derrame pleural. Grandes vasos mediastínicos de trayecto y calibre normal. Corazón de tamaño normal. Reservorio de quimioterapia en el pectoral derecho, con el extremo distal en vena cava superior. Hernia hiatal por deslizamiento.

Impresión:
Enfermedad pulmonar multifocal, posiblemente manifestación de toxicidad a drogas.